Hallazgos:
Tráquea y bronquios principales permeables y de calibre normal. No se observan nódulos pulmonares, focos de condensación ni signos de enfermedad intersticial. Superficies pleurales normales, sin derrame. Grandes vasos de configuración y calibre conservado. Corazón de tamaño normal. No se observan linfonodos hiliares o mediastínicos aumentados de tamaño. Linfonodo cervical derecho prominente, mide 8 mm de diámetro en su eje menor.

Impresión diagnóstica:
Examen sin hallazgos sugerentes de diseminación secundaria intratorácica. Linfonodo cervical derecho inferior prominente.